TC de tórax

Hallazgos:
Árbol traqueo bronquial principal permeable. Persiste un nódulo de 5-6 mm en el lóbulo medio, sin variaciones respecto a controles previos. Se observa tenues opacidades en vidrio esmerilado en la región apical del pulmón izquierdo, podrían ser de origen inflamatorio. Bandas atelectásicas en ambas bases pulmonares, sin variación. No observo derrame pleural. No observo neumotórax. Persiste un nódulo inframamario a nivel de la pared torácica derecha, sin variaciones respecto a control previo. Aorta y arteria pulmonar de calibre normal. Corazón de tamaño normal. No hay derrame pleural ni pericárdico.

Impresión diagnóstica:
Control de nódulo pulmonar derecho, estable. Tenues opacidades en vidrio esmerilado, en el vértice izquierdo.